Hallazgos: Se obtuvo buena opacificación del territorio arterial pulmonar, hay acentuado artefacto de movimiento respiratorio que limita para evaluación de las bases. Tronco y ramas principales de arteria pulmonar de calibre normal, permeables. No se demostró imagen de tromboembolismo. Corazón de tamaño levemente aumentado, sin dilatación de VD. Aorta torácica poco opacificada, presenta un diámetro 42 mm aproximadamente en su segmento ascendente. Sonda enteral por esófago torácico con extremo distal a nivel gástrico. No observo adenopatías hiliares ni mediastínicas. No hay derrame pleural, ni pericárdico. Árbol traqueobronquial principal permeable. Parénquima pulmonar escasamente insuflado, con opacidades basales de predominio posterior, probablemente debidas a hipoventilación.
Impresión: Examen negativo para tromboembolismo pulmonar. Opacidad de aspecto hipo ventilatoria en las bases pulmonares. Ectasia de aorta ascendente, cardiomegalia.